TC DE TÓRAX

HALLAZGOS:
Bronquio segmentario posterior del lóbulo superior derecho ocluido, asociado a bandas cicatriciales en el parénquima adyacente. El resto del árbol tráqueo-bronquial principal se observa permeable. Grandes vasos mediastínicos de trayecto y calibre normal. Pulmones bien insuflados, sin imágenes de condensación. Nódulos mal definidos en vidrio esmerilado de 7mm en el lóbulo medio y de 5mm en lóbulo superior derecho, de aspecto inflamatorio. Opacidades lineales cicatriciales en base derecha. No se observa derrame pleural. Adenopatías paratraqueal derecha (hasta 14mm) y subcarinal de 11 mm. Linfonodo axilar derecho de 10 mm. Corazón de tamaño normal. Cambios de esófagoyeyuno anastomosis.

IMPRESIÓN:
Adenopatías mediastínicas paratraqueal derecha y subcarinal. Pequeños focos en vidrio esmerilado que pueden ser inflamatorios.